HALLAZGOS:
Examen técnicamente adecuado, con buena opacificación de la arteria pulmonar y sus ramas. Se observan defectos de llene compatibles con trombos a nivel de las arterias segmentarias de gran parte del pulmon derecho con compromiso de la arteria interlobar y rama pulmonar principal izquierda con extensión a ramas segmentarias para el LSI, lingula y segmentos basales. Tronco de la arteria pulmonar de 27 mm de diámetro. Aumento de tamaño de cámaras cardiacas derechas, con relación VD/VI > 1, lo que sugiere signos de sobrecarga ventricular. Resto de grandes vasos mediastínicos sin alteraciones. No se observan linfonodos mediastínicos aumentados de tamaño. Derrame pleural bilateral de moderada cuantía a derecha y leve a izquierda. Pericardio sin alteraciones. Árbol traqueo-bronquial principal permeable. Atelectasia parcial de ambos lóbulos inferiores. No se identifican imágenes de condensación. Esqueleto torácico sin lesiones traumáticas ni infiltrativas evidentes. Moderada cantidad de ascitis.

IMPRESIÓN:
Tromboembolismo pulmonar con signos de sobrecarga ventricular derecha. Derrame pleural bilateral de moderada cuantía a derecha y leve a izquierda asociada a atelectasia parcial de ambos lóbulos inferiores. Moderada cantidad de ascitis.